Informe de TC de tórax
Hallazgos: Árbol traqueo bronquial principal permeable. Engrosamiento de las paredes bronquiales e impactación mucosa. Opacidad en banda de aspecto cicatricial en lóbulo superior derecho y lóbulo medio. Engrosamientos pleuroparenquimatosas apicales bilaterales. Han desaparecido las opacidades descritas en ubicación peribronquial superior izquierda y en el segmento lateral del LM. Además la otra opacidad nodular del lóbulo superior izquierdo descrita en el examen previo en la imagen 86, no es visualizada en este estudio. Se ha agregado una opacidad nodular irregular de 11 mm en segmento basal posterior del LID (imagen 173), asociada a varias densidades centrolobulillares con morfologia en "arbol en brote" en el parenquima adyacente. Bandas atelectásica subsegmentaria basal izquierda. No se observan focos de condensación. Corazón de tamaño normal. Calcificaciones en válvula aórtica y en vasos coronarios Grandes vasos mediastínicos de trayecto y calibre conservado. Placas parietales calcificadas aórticas y en vasos supraaórticos. Persiste adenopatía paratraqueal derecha de 11 mm. No se observan otras adenopatías. Esqueleto torácico sin lesiones de aspecto agresivo. Hernia hiatal por deslizamiento.
Impresión: Resolución de nódulos descritos en estudio previo. Aparición de una opacidad nodular en LID, y densidades en arbol en brote, compatibles con bronquiolitis infecciosa. Resto sin cambios.